Informe de TC de tórax
Hallazgos: Árbol tráqueo-bronquial principal permeable. Pulmones sin imágenes de condensación ni nódulos mayores a 4 mm. Leve enfisema centrolobulillar, sin cambios significativos. No se observa derrame pleural. No se observa linfonodos mediastínicos aumentados de tamaño. Corazón de tamaño normal. Grandes vasos mediastínicos de trayecto y calibre normal. Cambios degenerativos de la columna dorsal, destacando áreas de esclerosis en la porción anterior de los cuerpos vertebrales dorsales medios.
Impresión: Sin evidencia de diseminación torácica de primario conocido. Leve enfisema centrolobulillar.